TC DE TÓRAX

DESCRIPCIÓN DE HALLAZGOS:
Vía aérea principal permeable. Secreciones en el lumen de la tráquea. Engrosamiento difuso de las paredes bronquiales. No se observa focos de condensación ni nódulos pulmonares. No se observa derrame pleura ni neumotórax. Grandes vasos mediastínicos de calibre conservado. Corazón de tamaño normal. No se observa adenopatías. Secuelas de fracturas múltiples en arcos costales anteriores y posteriores derechos y escápula derecha, que determinan deformidad de la caja torácica. Imagen hipodensa con densidad de tejido adiposo en la escápula izquierda, posiblemente por reemplazo adiposo. Disminución de altura de cuerpos vertebrales T7, T8 y T9.

IMPRESIÓN DIAGNÓSTICA:
Secuelas de fracturas costales derechas y escapulares. Acuñamientos vertebrales dorsales.